Tomografía computada de tórax

Descripción de hallazgos:
Tráquea y bronquios principales de calibre conservado y permeables. Aorta, arteria pulmonar y vasos supraaórticos de calibre conservado y permeables. No se observan linfonodos mediastínicos aumentados de tamaño. Parénquima pulmonar con densidad conservada. En el segmento basal y medial del lóbulo inferior izquierdo se observa pequeña formación quística aérea de 11 mm de diámetro. No se observan focos de condensación ni derrame pleural. Pequeños engrosamientos pleurales nodulares en la cupula frenica derecha, de aspecto inespecifico Cavidades cardíacas sin alteraciones.

Impresión diagnóstica:
Pequeños engrosamientos pleurales nodulares de aspecto inespecifico en la cupula frenica derecha.